Tomografía computada de tórax

Hallazgos:
Dilatación aneurismática de la aorta torácica parcialmente trombosado que se extiende desde su porción ascendente hasta el tercio proximal de su segmento abdominal , que presenta las siguientes medidas: - Diámetro antero-posterior: 71 mm - Diámetro transverso: 72 mm - Lumen efectivo mínimo: 26 mm - Lumen trombosado: 32 mm. Identificandose en su tercio inferior un tenue contorno hiperdenso en semi-luna asociado a perdida de su normal contorno al contactar los cuerpos vetebrales de la región lumbar, lo que sugiere signos de rotura inminente. No se identifica extravasación del medio de contraste ni cambios inflamatorios del tejido adiposo peri aórtico. Medidas de la Aorta: Segmento Medida (mm) Anillo valvular aórtico 28 Porción sinusal 40 Unión sino-tubular 38 Aorta ascendente proximal 47 Aorta ascendente distal 44 Arco aórtico 42 Aorta descendente 72 Aorta infradiafragmática 66 Aorta a la altura del tronco celíaco 54 Aorta a la altura de la arteria mesentérica superior 49 Aorta a la altura de las arterias renales 34 Aorta infrarrenal 26 Ateromatosis cálcica de aorta y troncos supra-aorticos, destacando a nivel del tercio medio de la arteria subclavia izquierda la presencia de una estenosis menor de 50%. Tronco de la arteria pulmonar de 29 mm de diámetro. Corazón de tamaño normal. Ateromatosis cálcica de las arterias coronarias. No se observan linfonodos mediastinicos aumentados de tamaño. No se observa derrame pleural. Pericardio sin alteraciones. Árbol traqueo-bronquial principal permeable. No se observa focos de condensación. Engrosamiento bronquial asociado a bronquiectasias cilindricas bilaterales. Discreto patrón reticular fino periferico, bilateral de predominio en las bases. Sin áreas de panalización. Moderado enfisema centrolobulillar y paraseptal bilateral de predominio de lobulos superiores. No se observan nódulos de aspecto sospechoso. Esqueleto óseo torácico sin lesiones traumáticas ni infiltrativas evidentes. Quiste renal derecho de aspecto simple, mide 19 mm.

Impresión:
Aneurisma de aorta tóraco-abdominal parcialmente trombosado, de mayor tamaño en la aorta descendente (72 mm). Tenue hiperdensidad intratrombótica en la aorta descendente distal, hallazgo que puede estar relacionado con una rotura inminente. Ateromatosis aorto-coronaria. Placa de ateroma en el tercio medio de la arteria subclavia izquierda que no determina estenosis significativa. Enfisema pulmonar con mininos elementos de fibrosis bilaterales. Bronquiectasias bilaterales.